TC de tórax

Hallazgos:
En el territorio vascular pulmonar no se observan defectos de llene que sugieran tromboembolismo. El tronco de la arteria pulmonar es de calibre normal, mide 23 mm. Corazón de tamaño normal. Severo derrame pericárdico, sin evidente engrosamiento o nodularidad. Aorta torácica de trayecto y calibre conservado. Placas de ateroma en la pared aórtica. Dilatación de vena cava superior e inferior. Linfonodos mediastínicos normales. En el parénquima pulmonar destaca una masa en el LS derecho de aspecto neoplásico que compromete el segmento apical, de 6,6 x 3,6 cm de diámetro, adherido a la pleura mediastínica, sin evidentes signos de invasión. Esta lesión se extiende en parte también al segmento anterior. En el resto del parénquima se observan numerosos nódulos de distintos tamaños, distribuidos al azar de hasta 8 mm de diámetro, compatibles con implantes secundarios. Leve derrame pleural bilateral mayor derecha. Engrosamiento peribronquial en ambas regiones hiliares con adenopatías en el lado derecho, de hasta 16 mm. En la estructura ósea destaca una lesión lítica expansiva del aspecto lateral de la sexta costilla derecha con imagen de partes blandas asociado.

Impresión:
Examen sin hallazgos sugerentes tromboembolismo pulmonar. Severo derrame pericárdico con algunos signos sugerentes de taponamiento. Masa pulmonar en el LSD de aspecto neoplásico. Metástasis pulmonares. Leve derrame pleural bilateral. Metástasis ósea costal derecha.